Antecedentes clínicos: Control neumonitis por hipersensibilidad. Se cuenta con tomografía de octubre en dos meses para comparar.
Hallazgos: Ha disminuido significativamente el vidrio esmerilado difuso al comparar con estudio anterior. También han regresado algunas opacidades reticulares de predominio central. Ha regresado los signos de compromiso inflamatorio de la vía aérea distal. Persisten algunos bronquios dilatados en situación periférica, con paredes levemente engrosadas. No se observan focos de condensación ni derrame pleural. Corazón y grandes vasos sin cambios. Tronco de la arteria pulmonar mide 29 mm. Corazón de tamaño normal. No se observan adenopatías mediastínicas o hiliares. Estructura ósea sin lesiones.
Impresión diagnóstica: Disminución significativa del compromiso intersticial al comparar con estudio anterior, particularmente el vidrio esmerilado. Regresión de los signos de compromiso infeccioso de la vía aérea.